Hallazgos:
Examen técnicamente adecuado, con buena opacificación de la arteria pulmonar y sus ramas principales. Defectos de llene compatibles con trombos las ramas para el segmento lateral del lóbulo medio y segmento posterior del lóbulo superior derecho. Tronco de la arteria pulmonar de 28 mm de diámetro. Cámaras cardiacas de tamaño conservado, con relación VD/VI < 1. Ateromatosis coronaria. Restantes vasos mediastínicos de trayecto conservado, permeables. Placas de ateroma calcificadas en el arco aórtico y aorta descendente. No se observa derrame pleural. Pericardio sin alteraciones. Árbol traqueo-bronquial principal permeable. Ascenso del hemidiafragma izquierdo, con desplazamiento del mediastino a derecha. No se observa imágenes de condensación ni nódulos mayores de 5 mm. Bandas atelectásicas basales derechas y atelectasia parcial del lóbulo inferior izquierdo. No se observa linfonodos mediastínicos aumentados de tamaño. Esqueleto torácico sin lesiones de aspecto agresivo. Lesión hipodensa del segmento VII hepático de 55 mm, que posiblemente corresponde a un quiste. Divertículos en marco cólico. Pequeño nódulo suprarrenal izquierdo de 11 mm.

Impresión:
Tromboembolismo pulmonar segmentario derecho sin signos de sobrecarga ventricular derecha. Ateromatosis de la aorta y coronaria. Ascenso diafragmático izquierdo, que puede estar dado por parálisis diafragmática.